Hallazgos:
Árbol tráqueo-bronquial principal permeable. Pulmones adecuadamente insuflados, sin imágenes de condensación. Estabilidad en el número y tamaño de los nódulos pulmonares conocidos; subsólidos de 4 mm en los segmentos apical del LSD (imagen 91) y apicoposterior del LSI (imagen 78), y solido de 6 mm en el segmento inferior de la lígula (imagen 248). No han aparecido otros nódulos sospechosos. No se observa derrame pleural ni neumotórax. Corazón de tamaño normal, sin derrame pericárdico. Grandes vasos mediastínicos permeables, de trayecto y calibre normales. Reservorio de quimioterapia en región pectoral derecha, con extremo distal del catéter en vena cava superior. Adenopatías paracardíaca derecha de 7 mm y de la cadena mamaria interna derecha de 5 mm. Resto de los linfonodos mediastínicos son de tamaño normal. Esqueleto torácico sin lesiones óseas traumáticas o infiltrativas.

Impresión diagnóstica:
Estabilidad en el número y tamaño de los pequeño nódulos pulmonares bilaterales. Adenopatías paracardíaca y mamaria interna derechas, estables.